Informe de TC de tórax

Hallazgos:
Árbol tráqueo-bronquial principal permeable. Grandes vasos mediastínicos de trayecto y calibre normal. Persiste imagen nodular del segmento anterior del lóbulo superior derecho. No ha aumentado de tamaño y sus bordes actualmente se observan algo irregulares. No se observa derrame pleural. No se observa linfonodos mediastínicos aumentados de tamaño. Corazón de tamaño normal.

Impresión diagnóstica:
Nódulo pulmonar persistente, posiblemente neoplásico.